Tomografía computada de tórax
Antecedentes clínicos: Obs bronquiectasias.
Descripción de hallazgos: Tráquea y bronquios permeables. Traqueocele lateralizado a derecha. Leve engrosamiento bronquial bilateral. Algunas dilataciones bronquiales cilíndricas patológicas bilaterales más evidentes en el segmento anterior del lóbulo superior derecho, lóbulo medio y língula. Impactación mucosa bronquial aislada en el LII y LSD. No se observan focos de condensación ni nódulos sospechosos. Superficies pleurales normales, sin derrame. Aorta torácica y arteria pulmonar de calibre conservado. Corazón de tamaño normal. No se observan adenopatías hiliares o mediastínicas. Linfonodos cervicales inferiores y axilares normales. Estructura ósea sin lesiones destructivas o infiltrativas.
Impresión diagnóstica: Bronquiectasias cilíndricas bilaterales y escasas imágenes de impactación mucosa de la vía aérea.